TC de tórax
Hallazgos: Los pequeños nódulos pulmonares visibles en estudio previo no presentan cambios. Todos ellos son menores de 5 mm. No han aparecido otros nódulos. No se observa derrame pleural. Linfonodos hiliares y mediastínicos normales. Corazón y grandes vasos sin variaciones.
Impresión diagnóstica: Pequeños nódulos pulmonares de naturaleza indeterminada sin cambios al comparar con estudio anterior.